Informe de TC de tórax
Descripción de hallazgos: Árbol traqueo-bronquial principal permeable. Persiste engrosamiento bronquial de similar distribución a la descrita en estudio previo. Las lesiones cavitadas confluentes de los tercios medio e inferior de ambos pulmones y de distribución peribronquial, presentan leve disminución del grosor de sus paredes, sin otros cambios significativos. Han disminuido levemente los focos de condensación descritos en el lóbulo medio. Pequeñas calcificaciones parenquimatosas sin variaciones. Algunos de los nódulos de mayor tamaño descritos en los segmentos apical y posterior del LSD y en el segmento superior del LID, han disminuido levemente de tamaño y se han cavitado. Leve engrosamiento pleural lateral y derrame laminar izquierdo sin cambios. Corazón de tamaño normal. Grandes vasos mediastínicos de calibre y trayecto normales. Ateromatosis aortocoronaria. No se observa linfonodos mediastínicos aumentados de tamaño. Fracturas costales derechas con signos de consolidación y fractura por aplastamiento de T7 sin cambios. Bocio difuso.
Impresión diagnóstica: Extensas cavitaciones pulmonares bilaterales con disminución del grosor de sus paredes, de similar extensión que en estudio previo. Cavitación de nódulos pulmonares descritos con anterioridad. Resto sin variaciones significativas.